TC DE TÓRAX

DESCRIPCIÓN DE HALLAZGOS:
Arteria pulmonar dilatada de 34 mm. No se observa tromboembolismo pulmonar agudo ni crónico. No se identifica dilatación de arterias bronquiales. Aorta de calibre normal, con algunas placas de ateroma calcificadas en cayado. Corazón de tamaño normal, sin dilatación de cavidades derechas. Tráquea y bronquios permeables. Leve engrosamiento difuso de las paredes bronquiales. Pequeño traqueocele posterolateral derecho. Focos parcheados de vidrio esmerilado peribroncovascular y periférico en lóbulos superiores y bases pulmonares. No se observa áreas de condensación ni nódulos pulmonares de carácter sospechoso. No se identifica derrame pleural. No se identifica adenopatías en mediastino. No se observan lesiones óseas destructivas. Leves cambios degenerativos de la columna dorsal. Costilla cervical derecha.

IMPRESIÓN:
Signos de hipertensión pulmonar sin evidencias de tromboembolismo pulmonar agudo ni crónico. Enfermedad pulmonar difusa no fibrosante, caracterizada por vidrio esmerilado. Entre los diagnósticos diferenciales considerar colagenopatía y neumonitis por hipersensibilidad.